TC de tórax
Hallazgos: Árbol tráqueo-bronquial principal permeable. Signos de lobectomía superior derecha y parcial del lóbulo medio. No se observa foco de condensación. Múltiples nódulos y masas de distribución aleatoria en ambos campos pulmonares, de centro hipodenso, la mayoría de mayor tamaño que en estudio previo, por ejemplo ejemplo, nódulo en el segmento medial del lóbulo medio mide 19 mm (previamente 15 mm) otro nódulo del paracisural derecho mide 16 mm (previamente 7 mm) . La masa en el segmento basal medial del lóbulo inferior izquierdo, que contacta la superficie mediastínica, con extensión hiliar y mediastínica mide actualmente 58 x 50 mm de similar tamaño que en estudio previo. Mayor engrosamiento nodular irregular pleural izquierdo asociado a leve derrame pleural, de mayor cuantía. No se identifica neumotórax. Superficies pericardica sin alteraciones. Corazón de tamaño normal. Grandes vasos mediastínicos de calibre habituales. No se observa linfonodos mediastínicos mayores de 10 mm. Esqueleto torácico sin lesiones infiltrativas. Catéter de quimioterapia con reservorio en la región supraclavicular derecha con extremo distal del catéter en vena cava superior,
Impresión: Nódulos y masas pulmonares bilaterales, varios de mayor tamaño que en examen previo. Resto sin cambios significativos.